Informe de TC de tórax
Hallazgos: Árbol traqueo-bronquial principal permeable. Pulmones adecuadamente insuflados, sin imágenes de condensación. El nódulo sólido de 4 mm descrito en segmento superior de LII, no muestra variaciones significativas. Los tres nódulos subpleurales sólidos, menores de 4 mm, en los segmentos basal lateral del LII, basal posterior del LID y posterior del LSD, tampoco presentan cambios. No han aparecido nuevos nódulos. Superficies pleurales y pericardio sin alteraciones. Corazón de tamaño normal. Grandes vasos mediastínicos de trayecto y calibre normales. El tronco de la arteria pulmonar mide 24mm No se observan linfonodos mediastínicos aumentados de tamaño. Esqueleto torácico sin lesiones.
Impresión: Control de Ca. renal, sin variaciones significativas respecto a exámenes previos.